TC de tórax
Hallazgos: Árbol traqueobronquial principal permeable. No se identifican focos de condensación. Pequeño nódulo de 4 mm en segmento anterior del LSD (imagen 122), sin variaciones significativas. Granulomas calcificados menores de 3 mm en ambos lóbulos inferiores. Persisten algunas atelectasias subsegmentarias en lóbulo medio, língula y LII. Superficies pleurales y pericardio sin alteraciones. Corazón de tamaño normal. Grandes vasos mediastínicos de trayecto y calibre normales. Ateromatosis aórtica parcialmente calcificadas. No se observan linfonodos mediastínicos aumentados de tamaño. Esófago levemente dilatado de contenido hidroaéreo. No se identifica lesiones óseas traumáticas ni destructivas.
Impresión: Pequeño nódulo en el LSD, sin cambios.